TC de tórax
Descripción de hallazgos: Tráquea y bronquios principales permeables. Bronco estenosis del origen del lobar para el lóbulo medio. Dilatación cilíndrica de bronquios segmentarios distales en ambos lóbulos inferiores, y lóbulo medio. Trazas de enfisema. Tenues opacidades en vidrio esmerilado en lóbulos superiores, con aspecto de bronquiolitis respiratoria. Nódulo en vidrio esmerilado de 4 m lóbulo superior derecho (imagen de 67). Corazón de tamaño normal, grandes vasos mediastínicos de calibre y configuración habitual. Calcificación leve de la aorta torácica. Cambios postquirúrgicos de gastrectomía parcial longitudinal.
Impresión: Bronco estenosis del lóbulo medio. Bronquiectasias en lóbulo medio y ambos lóbulos inferiores. Mínimo enfisema. Signos de bronquiolitis respiratoria.